Tomografía computada de tórax

Hallazgos:
Vía aérea principal traqueo-bronqueal permeable. Pulmones insuflados, no se observan imágenes de condensación o nódulos mayores a 4 mm de diámetro. Superficies pleurales y pericárdicas sin alteraciones. Corazón de tamaño normal. Grandes vasos mediastínicos de trayecto y calibre normal. El tronco de la arteria pulmonar mide 22 mm. y la aorta ascendente mide 31 mm. Calcificaciones aisladas en pared de troncobraquiocefálico. No se observan linfonodos mayores a 10 mm. En particular no se observan adenopatías ni proceso expansivo supraclavicular izquierdo. Esqueleto torácico sin alteraciones destructivas.

Impresión diagnóstica:
Tomografía computada dentro de límites normales.